TC DE TÓRAX

DESCRIPCIÓN DE HALLAZGOS:
Árbol traqueo-bronquial principal permeable. No se observa imágenes de condensación. Nódulo sólido de 2 mm en el segmento anterior del lóbulo superior izquierdo, de carácter indeterminado. No se observa nódulos sospechosos. Superficies pleurales y pericardio sin alteraciones. Corazón de tamaño normal. Grandes vasos mediastínicos de calibre normales. Arteria subclavia derecha aberrante, de curso retro esofágico. No se observan linfonodos mediastínicos aumentados de tamaño. Esqueleto torácico sin lesiones traumáticas ni destructivas.

IMPRESIÓN:
Nódulo de 2 mm en el segmento anterior del lóbulo superior izquierdo, de carácter indeterminado. Múltiples imágenes quísticas hepáticas.